TOMOGRAFÍA COMPUTADA DE TÓRAX

HALLAZGOS:
Árbol traqueo-bronquial principal permeable. No se observa imágenes de condensación ni nódulos mayores de 5 mm. Superficies pleurales y pericardio sin alteraciones. Distancia mínima pericardio-esternal: 13 mm. Corazón de tamaño normal. Grandes vasos mediastínicos de trayecto y calibre normales. No se identifica placas calcificadas en aorta ascendente ni en el arco aórtico. Escasas placas calcificadas en el origen de la arteria subclavia izquierda. Extensas calcificaciones en arterias coronarias. No se observa linfonodos mediastínicos aumentados de tamaño. Esqueleto torácico sin lesiones traumáticas o infiltrativas.

IMPRESIÓN:
Ateromatosis coronaria.